Tomografía computada de tórax
Hallazgos: El árbol traqueo bronquial principal se observa permeable. Nódulo con atenuación en vidrio esmerilado de 3,6 mm. de diámetro en el segmento apical del lóbulo superior derecho. También se observa una opacidad en vidrio esmerilado de contorno irregular en el segmento basal posterior del lóbulo inferior derecho. Las estructuras vasculares mediastinicas no presentan alteraciones salvo algunas placas calcificadas en las paredes aórticas. Calcificaciones en arterias coronarias. Cámaras cardiacas de tamaño normal.
Impresión diagnóstica: Pequeño nódulo pulmonar y opacidad focal de naturaleza indeterminada en lóbulo superior y lóbulo inferior derecho. Ateromatosis calcica aortica y coronaria.